Descripción de hallazgos: Tráquea y bronquios principales permeables. Pulmones adecuadamente insuflados, no se identifica condensaciones ni elementos que sugieran fibrosis. Nódulos sólidos en el lóbulo medio (imagen 137 y 143, 177, 216), el mayor de hasta 4mm en el segmento lateral (imagen 185). Nódulo sólido en el segmento posterior del lóbulo inferior de 5 mm (imagen 202). No se observan signos de enfermedad pulmonar intersticial o sugerentes de atrapamiento aéreo en este control. No se identifica engrosamiento pleural ni derrame. Linfonodos mediastínicos menores de 10 mm. Grandes vasos mediastínicos de tamaño conservado. Ateromatosis cálcica del cayado aórtico. Corazón de tamaño normal. Ateromatosis coronaria. No se observa derrame pericárdico. Esqueleto torácico sin lesiones infiltrativas.
Impresión: Examen sin hallazgos sugerentes enfermedad pulmonar difusa. Pequeños nódulos pulmonares sin variaciones.